Hallazgos:
Tubo endotraqueal en posición adecuada. Línea venosa en aurícula derecha. No se observa neumotórax. Derrame pleural bilateral extenso a derecha y de moderada cuantía a izquierda. Focos de condensación y de atenuación en vidrio esmerilado parchados en ambos pulmones comprometiendo todos lo lóbulos, compatibles con focos neumónicos asociados a distress. Sonda trans esofágica avanzada hasta estómago. Discreto aumento de tamaño de las cámaras cardiacas. No se observa derrame pericárdico.